Hallazgos: Se obtiene adecuado contraste de la arteria pulmonar y sus ramas. No se observan defectos de llene intraluminal sugerentes de trombos. El tronco de la arteria pulmonar mide 3.1 cms. Árbol traqueo bronquial principal permeable. En los segmentos basales de ambos lobulos inferiores se observan engrosamientos septales y áreas de vidrio esmerilado; asociado a edema intersticial axial. Bandas atelectasicas en el segmento lingular inferior. Leve derrame pleural bilateral. No se observan linfonodos mediastínicos aumentados de tamaño. Aumento del tamaño cardiaco. Relación VD/VI menor a 1. Placas de ateroma calcificadas en aorta torácica. Colelitiasis. IMRESIÑON TOMOGRAFICA: Examen negativo para tromboembolismo pulmonar. Signos de congestión e hipertensión pulmonar. Leve derrame pleural bilateral.